TOMOGRAFÍA COMPUTADA DE TÓRAX

HALLAZGOS:
Árbol tráqueo-bronquial principal permeable. Pulmones bien insuflados, en ambos segmentos anteriores de los lóbulos superiores se observan pequeñas opacidades en vidrio esmerilado. focos periféricos de condensación asociados a imágenes de árbol en brote en los segmentos posteriores de ambos lóbulos inferiores. No se observa derrame pleural. No se observa linfonodos mediastínicos aumentados de tamaño. Leve dilatacion del tronco de la arteria pulmonar, llegando a medir 3.1cm a nivel de la bifurcación. Ateromatosis calcica del cayado y aorta descendente. Corazón de tamaño normal. Multiples lesiónes oseas mixtas, predominantemente líticas en manubrio esternal, escapula derecha, cuerpo de la quinta vértebra dorsal y en arco posterior de la décima costilla derecha. Colelitiasis.

IMPRESIÓN DIAGNÓSTICA:
Focos de condensación en ambos lobulos inferiores. Lesiones óseas múltiples. Ateromatosis cálcica de la aorta. Colelitiasis.